Tomografía computada de tórax
Descripción de hallazgos: Examen técnicamente adecuado, con buena opacificación de la arteria pulmonar y sus ramas. No se observan defectos de llene en el árbol arterial pulmonar compatibles con trombos. Tronco de la arteria pulmonar de 26 mm de diámetro. Cámaras cardiacas de tamaño conservado, con relación VD/VI < 1. Ateromatosis cálcica de arterias coronarias. Grandes vasos mediastínicos de directos habituales. Ateromatosis parietal aórtica y de vasos supraaórticos. No se observan linfonodos mediastínicos aumentados de tamaño. Pericardio sin alteraciones. Derrame pleural bilateral leve a moderado, algo mayor derecha, asociado a atelectasias pasivas sub segmentarias Árbol traqueo-bronquial principal permeable. Engrosamiento septal liso. Nnódulos centro lobulillares y vidrio esmerilado de predominio peribroncovascular mayores en el lóbulo medio y la língula. Multiples nódulos bilaterales el mayor de 8 mm en el lóbulo medio (Imagen 201). Esqueleto torácico sin lesiones infiltrativas evidentes. Hígado disminuido de densidad en forma difusa.
Impresión diagnóstica: Examen sin evidencias de tromboembolismo pulmonar. Edema pulmonar intersticial. Los cambios descritos en el lóbulo medio y língula pueden estar en un contexto inflamatorio-infeccioso. Nódulos pulmonares bilaterales inespecíficos. Ateromatosis aorto-coronaria y de vasos supraaórticos. Esteatosis hepática difusa.